TC de tórax
Hallazgos: Tráquea y bronquios principales permeables. Pequeñas impactaciones mucosas de la vía aérea distal en el segmento anterior del lóbulo superior derecho. Signos de lobectomía inferior derecha. No han aparecido focos de condensación. Ha aparecido un nódulo en segmento lateral del lóbulo medio de 4 mm (imagen 192). Nódulo subpleural apicoposterior izquierdo (imagen 111), sin cambios. No se observa derrame pleural. Corazón de tamaño normal, sin derrame pericárdico. Grandes vasos mediastínicos de trayecto y calibre habitual. Placas de ateroma cálcicas aórticas y en tronco braquiocefálico derecho. Reservorio de quimioterapia en el tejido celular subcutáneo prepectoral izquierdo con extremo distal insinuado en vena cava superior. No se observan linfonodos mediastínicos aumentados de tamaño. Pequeña hernia hiatal por deslizamiento. Estructura ósea sin lesiones de aspecto agresivo.
Impresión: Aparición de pequeño nódulo en el lóbulo medio. Resto sin cambios significativos.